Tomografía computada de tórax

Hallazgos:
Leve neumotórax izquierdo con tubo de drenaje ubicado en espacio pleural relación a la región apical izquierda. Árbol traqueo-bronquial principal permeable, con marcado engrosamiento bronquial difuso. Secreciones en bronquio para el lóbulo inferior derecho y en algunos de sus bronquios segmentarios. Bronquiectasias por tracción en lóbulos superiores con calcificaciones endobronquiales en segmento ápico posterior del lóbulo superior derecho. Opacidades parenquimatosas retractiles biapicales, con algunas calcificaciones, posiblemente cicatriciales. No se identifican nódulos sospechosos. Extenso enfisema panlobulillar, con mayor compromiso hacia los lóbulos superiores. Múltiples bulas pulmonares de mayor cuantía y tamaño hacia los ápices. Leve derrame pleural izquierdo de densidad líquida, con un pequeño porción anterior, sin signos de loculación. Corazón de tamaño normal. Calcificaciones en vasos coronarios. No se observa derrame pericárdico. Grandes vasos mediastínicos de calibre y trayecto conservados. Ateromatosis calcificada aórtica y de arteria subclavia izquierda. Extenso neumomediastino y enfisema de partes blandas de la pared toracoabdominal, en regiones axilares y cervical bilateral No se observa linfonodos mediastínicos aumentados de tamaño. Esqueleto torácico sin lesiones traumáticas ni infiltrativas evidentes.

Impresión:
Leve neumotórax izquierdo. Severo enfisema pulmonar asociado a múltiples bulas enfisematosas. Leve derrame pleural izquierdo Ateromatosis aortocoronaria. Extenso neumomediastino y enfisema de partes blandas según lo descrito.